TC de tórax

Hallazgos:
Tráquea y bronquios principales permeables. Se observa leve disminución de tamaño de masa en lóbulo superior izquierdo, que se extiende hacia el mediastino, con compromiso de las estructuras vasculares adyacentes y que engloba la rama izquierda de la arteria pulmonar. Ha disminuido significativamente el componente atelectásico y el derrame pleural en lóbulo superior ipsilateral. Nódulo de 5 mm en el LSI. En el lóbulo inferior izquierdo han aparecido focos de relleno alveolar y en vidrio esmerilado en el espesor del enfisema que le dan un aspecto pseudocavitado. La opacidad nodular en el segmento apical del lóbulo superior derecho y algunos nódulos pulmonares bilaterales permanecen sin cambios significativos. Extenso enfisema pulmonar centroacinar y paraseptal bilateral. Aorta y tronco de la arteria pulmonar permeables y de calibre conservado. Corazón de tamaño normal. No se observa derrame pericárdico. Linfonodos mediastínicos sin variaciones significativas. Pequeño nódulo suprarrenal izquierdo de 14 mm. sin cambios.

Impresión diagnóstica:
Control de neoplasia pulmonar izquierda, que muestra leve disminución del tamaño de la masa a nivel central en el lóbulo superior, con disminución del componente atelectásico. Disminución del derrame pleural superior izquierdo. Focos de relleno alveolar y en vidrio esmerilado en el LII inespecífico que podría corresponder a un compromiso inflamatorio o extensión de su enfermedad neoplásica. Linfonodos mediastínicos sin variaciones significativas.